TC DE TÓRAX
DESCRIPCIÓN DE HALLAZGOS: Árbol traqueobronquial principal permeable. Parénquima pulmonar de volumen y arquitectura normal, presentando enfisema moderado de distribución preferente centrolobulillar y predominio lóbulos superiores. No observo nódulos pulmonares sospechosos. No hay alteraciones de la pleura, ni el pericardio. No observo lesión ósea destructiva. Corazón y vasos mediastínicos de calibre y genera conservado, dilatación de la raíz aórtica a 40 mm. que no ha variado. No observo linfoadenopatías mediastínicas.
IMPRESIÓN DIAGNÓSTICA: Sin cambios significativos.